Hallazgos: Árbol traqueo-bronquial principal permeable. No se identifican focos de condensación ni nódulos pulmonares. Superficies pleurales y pericardio sin alteraciones. Corazón de tamaño normal. Grandes vasos mediastínicos de calibre conservado. El tronco de la arteria pulmonar mide 29 mm en el límite superior de la normalidad. Aorta elongada, tortuosa, ateromatosis del arco aórtico, de la aorta descendente y en el origen de los vasos supraaórticos. No observo linfonodos hiliares ni mediastínicos aumentados de tamaño. Esqueleto torácico sin lesiones óseas traumáticas ni infiltrativas. Espondilosis dorsal multisegmentaria. Nódulos tiroideos a izquierda.
Impresión: Ateromatosis cálcica aórtica y de troncos supraaórticos.